Informe de TC de tórax

Descripción de hallazgos:
Artefactos de movimientos respiratorios. Menor insuflación pulmonar. Tráquea y bronquios de calibre normal, permeables. Linfonodo subcisural en lóbulo inferior derecho. No se han agregado lesiones nodulares pulmonares ni áreas de condensación. Atelectasia subsegmentaria en la língula. Leve incremento del compromiso en vidrio esmerilado peribroncovascular y periférico de predominio en ambos lóbulos inferiores. No se ha agregado derrame pleural. Arteria pulmonar de calibre conservado. Aorta de calibre y trayecto normal, con placas de ateroma cálcicas en cayado. Corazón de tamaño normal. Catéteres de quimioterapia yugular derecho con extremo distal en vena cava superior. Tronco vasculares supraaórticos sin variación. No se han agregado adenopatías mediastino ni hiliares. Pared torácica sin lesiones. No se han agregado lesiones óseas destructivas.

Impresión diagnóstica:
Control Ca de colon. Examen sin evidencias de compromiso metastásico por su enfermedad de base. Vidrio esmerilado bibasal inespecífico, sin cambios significativos. Puede estar contexto de un compromiso intersticial inicial.